Tomografía computada de tórax
Hallazgos: Tráquea y bronquios permeables. Bronquiectasias cilíndricas de la língula, lóbulo medio y lóbulos inferiores, sin cambios. No se observan focos de condensación. Fina banda parenquimatosa en el segmento posterior del lóbulo superior derecho, sin cambios. Nódulos pulmonares subpleurales bilaterales de hasta 5 mm sin cambios. Pequeños nódulos calcificados bilaterales aislados, benignos. No han aparecido nuevos nódulos. Leve enfisema paraseptal y trazas de centroacinar, estable. No se observa derrame pleural ni pericárdico. Corazón de tamaño normal. Grandes vasos mediastínicos permeables y de calibre conservado. Ateromatosis aórtica, supraaórtica y coronaria. Reservorio de quimioterapia pectoral derecho con extremo distal en vena cava superior. No se observan adenopatías mediastínicas, hiliares ni axilares. Pequeños nódulos tiroideos hipodensos en el lóbulo derecho, de hasta 6 mm. No se observan lesiones óseas de aspecto agresivo.
Impresión: Nódulos pulmonares estables. Leve enfisema pulmonar y bronquiectasias bilaterales sin variaciones significativas. Nódulos tiroideos derechos. Resto sin cambios significativos que consignar.